Informe de TC de tórax
Descripción de hallazgos: Examen técnicamente adecuado, con buena opacificación de la arteria pulmonar y sus ramas. Se observan defectos de llene parciales que comprometen las arterias para los segmentos lateral y posterior del LII. A derecha se aprecian defectos de llene parciales que comprometen las arterias para los segmentos apical y anterior del LSD, arteria para el lobulo medio y en forma total la arteria para el lobulo inferior derecho, asociado a opacidad de base pleural en el segmento basal lateral y posterior derechos, que impresiona corresponder a un area de infarto. Pulmones parcialmente insuflados. Atelectasias subsegmentarias en el lóbulo medio y en el segmento basal ántero-medial izquierdo. Engrosamiento septal leve en el segmento anterior del LSI, inespecifico. Tronco de la arteria pulmonar aumentada de calibre, de 35 mm de diámetro. Se observa aumento del tamaño del ventrículo derecho, con relación VD/VI mayor a 1. Grandes vasos mediastínicos de trayecto conservado. No se observan linfonodos mediastínicos aumentados de tamaño. Hernia hiatal por deslizamiento con el estómago prácticamente en el tórax Mínima cantidad de líquido pleural derecho. Pericardio sin alteraciones. Árbol traqueo-bronquial principal permeable. Esqueleto torácico sin lesiones.
Impresión diagnóstica: Tromboembolismo pulmonar bilateral lobar y segmentario con signos de sobrecarga ventricular derecha. Opacidad basal derecha, que puede corresponder a un área de infarto o hemorragia Atelectasias subsegmentarias del lobulo medio y segmento basal anteromedial izquierdo. Gran hernia hiatal.